HALLAZGOS: Árbol tráqueo-bronquial principal permeable. Pulmones con pérdida de la arquitectura normal, caracterizada por engrosamiento septal central y periférico, opacidades reticulares subpleurales, bronquiectasias y bronquiolectasias por tracción, de predominio basal, asociado a focos de panalización en los segmentos basales del lóbulo inferior derecho. También se observa compromiso fibrótico de similares características peribroncovascular en los lóbulos superiores. Tenue patrón de atenuación en mosaico bilateral, con áreas de atrapamiento aéreo en el pulmón izquierdo. Grandes cavidades quísticas pulmonares en el lóbulo inferior derecho, de paredes bien definidas de hasta 3 mm, la mayor en el segmento superior de aproximadamente 7,6 cm. Quistes pulmonares peribronquiales izquierdos de hasta 14 mm. No se observa imágenes de condensación ni nódulos sospechosos. Superficies pleurales y pericardio sin alteraciones. Corazón aumentado de tamaño, con crecimiento de las cámaras derechas. Dilatación del tronco de la arteria pulmonar, que mide aproximadamente 33 mm. Grandes vasos mediastínicos de trayecto y calibre normales. Adenopatías hiliares bilaterales, de hasta 16 mm a derecha. Adenopatías cervicales inferiores izquierdas, subcarinal, paratraqueales en derechas, subaórticas y prevasculares de hasta 16 mm. Esqueleto torácico sin lesiones traumáticas ni infiltrativas evidentes. Nódulo hipodenso de aproximadamente 13 mm en el lóbulo tiroideo derecho. Lesión hipodensa de aproximadamente 21 mm en el lóbulo hepático izquierdo, de aspecto quístico.
IMPRESIÓN DIAGNÓSTICA: Enfermedad pulmonar intersticial difusa con fibrosis, con patrón de posible UIP. Cavidades aéreas pulmonares derechas, que pueden ser de origen secuelar o estar en contexto de enfermedad pulmonar de base. Adenopatías hiliares y mediastínicas. Signos de hipertensión pulmonar.